HALLAZGOS:
Árbol traqueo-bronquial principal permeable. No se observan focos de condensación. Nódulo sólido de 4 mm en el segmento superior del lóbulo inferior derecho (imagen 138), sin cambios. Banda atelectásica del lóbulo medio. Trazas de enfisema pulmonar centrolobulillar. No se observa derrame pleural. Corazón de tamaño normal. Pericardio sin alteraciones. Grandes vasos mediastínicos de trayecto y calibre normales. No se observan linfonodos mediastínicos aumentados de tamaño. Nódulo subcutáneo en la región dorsal derecha de 22 mm con algunas áreas de densidad adiposa. Esqueleto torácico sin lesiones traumáticas ni destructivas evidentes. Foco de enostosis en cuerpo vertebral de T12

IMPRESIÓN:
Nódulo pulmonar sólido en lóbulo inferior derecho, estable. Trazas de enfisema pulmonar centrolobulillar. Nódulo subcutáneo dorsal derecho de aspecto no agresivo y sin cambios. Puede ser adecuadamente caracterizado con ecografía.